TC de tórax

Hallazgos:
Árbol traqueo-bronquial principal permeable. Pulmones sin imágenes de condensación. Múltiples nódulos sólidos pulmonares bilaterales de distribución aleatoria, varios con centro hipodenso. A modo de ejemplo, los de mayor tamaño miden 26 mm en el segmento lateral del LII (imagen 215), dos de 18 mm en el segmento apical del LSD (imagen 59) y en el segmento basal lateral del LID (imagen 237) y conglomerados de 32 mm en el segmento ápico-posterior del LSI (imagen 89) y basal medial del lóbulo inferior derecho (199). Leve enfisema paraseptal y centrolobulillar. No se identifica derrame pleural ni neumotórax. Corazón de tamaño normal, sin derrame pericárdico. Grandes vasos mediastínicos de trayecto y calibre normales. Adenopatía hiliar derecha de 11 mm Esqueleto torácico sin lesiones infiltrativas ni traumáticas.

Impresión diagnóstica:
Nódulos pulmonares bilaterales, compatibles con implantes secundarios. Enfisema pulmonar. Adenopatía hiliar derecha.